HALLAZGOS: Árbol traqueo bronquial principal permeable. Pulmones sin imágenes de condensación ni nódulos pulmonares de aspecto sospechoso. Superficies pleurales y pericardio sin alteraciones. Cisura accesoria en el lóbulo superior izquierdo, como variante anatómica. Corazón de tamaño normal. Grandes vasos mediastínicos de trayecto normal. El tronco de la arteria pulmonar mide 24 mm. Pequeña placa de ateroma calcificada en aorta descendente. Linfonodos mediastínicos de tamaño normal. No se observa lesiones traumáticas ni infiltrativas en esqueleto torácico.
IMPRESIÓN: Ateromatosis aortica.